INFORME DE TC DE TÓRAX

HALLAZGOS:
Examen técnicamente adecuado, con buena opacificación de la arteria pulmonar y sus ramas. No se observan defectos de llene en el árbol arterial pulmonar compatibles con trombos. Tronco de la arteria pulmonar de 27 mm de diámetro. Cámaras cardiacas de tamaño conservado, con relación VD/VI < 1. Grandes vasos mediastínicos sin alteraciones. No se observan linfonodos mediastínicos aumentados de tamaño. Superficies pleurales y pericardio sin alteraciones. Árbol traqueo-bronquial principal permeable. Pulmones sin imágenes de condensación. Atelectasia cicatricial en el lóbulo superior izquierdo asociado a bronquiectasias cilíndricas varicosas y una de ellas quística, cambios cicatriciales y atelectasia en el segmento superior del lóbulo inferior izquierdo, sin cambios respecto al examen previo. Persisten los granulomas calcificados. Hernia hiatal por deslizamiento. Pequeño quiste hepático en el segmento V. Cambios degenerativos e hipercifosis dorsal.

IMPRESIÓN:
Examen sin evidencias de tromboembolismo pulmonar. Atelectasia cicatricial en el lóbulo superior izquierdo y segmento superior del lóbulo inferior izquierdo, sin cambios respecto a examen previo. Hernia hiatal por deslizamiento. Pequeño quiste hepático en el segmento V.